Informe de TC de tórax
Hallazgos: Examen del técnicamente adecuado con buena opacificación de la arteria pulmonar y sus ramas. No se observa defectos de llene en el árbol arterial pulmonar compatible con trombos. El tronco arterial pulmonar mide 21 mm de diámetro. Cámaras cardíacas de tamaño conservado, con relación VD/VI menor a 1. Ateromatosis cálcica y no cálcica aórtica y de vasos supraaórticos. No se observa linfonodos mediastínicos aumentados de tamaño. Tiroides aumentada de tamaño a expensas del istmo y lóbulo izquierdo. Superficies pleurales y pericardio sin alteraciones. Árbol traqueobronquial principal permeable. Escasas secreciones traqueales. Pulmones adecuadamente insuflados, sin imágenes de condensación. Sin nódulos pulmonares mayores de 5 mm. Bandas atelectásicas bibasales. Leve enfisema pulmonar centrolobulillar y algunos micronódulos centrolobulillares periféricos en los lóbulos superiores, posiblemente en relación con hábito tabáquico. Nódulo mamario derecho de 9 mm. Esqueleto óseo torácico sin lesiones de aspecto agresivo.
Impresión: Examen sin evidencia de tromboembolismo pulmonar. Bocio. Enfisema pulmonar. Ateromatosis aórtica y de vasos supraaórticos. Nódulo mamario derecho.